Hallazgos:
Examen técnicamente adecuado, con buena opacificación de la arteria pulmonar y sus ramas. No se observan defectos de llene en el árbol arterial pulmonar compatibles con trombos. Tronco de la arteria pulmonar de 24 mm de diámetro. Cámaras cardiacas de tamaño conservado, con relación VD/VI < 1. Grandes vasos mediastínicos sin alteraciones. Múltiples focos de vidrio esmerilado difusos en todos los lóbulos pulmonares y pequeño foco de condensación en língula. Engrosamiento parietal bronquial y bronquiectasias cilíndricas con abundantes tapones mucosos de predominio en lóbulos inferiores. No se observan linfonodos mediastínicos aumentados de tamaño. Superficies pleurales y pericardio sin alteraciones. Esqueleto torácico sin lesiones óseas traumáticas ni destructivas.

Impresión diagnóstica:
Examen sin evidencias de tromboembolismo pulmonar. Múltiples focos de vidrio esmerilado en todos los lóbulos pulmonares y pequeño foco de condensación en língula, posiblemente de origen inflamatorio - Infeccioso. Signos de enfermedad de la vía aérea, caracterizado por bronquiectasias, engrosamiento bronquial y tapones mucosos.